TC de tórax

Hallazgos:
Arbol tráqueo bronquial principal permeable. Opacidades reticulares periféricas en ambos campos pulmonares, sin claro gradiente craneocaudal, asociadas a algunas bronquiolectasias por tracción. Opacidades en vidrio esmerilado, mayores en lóbulos inferiores, sin cambios significativos respecto al examen previo. No se observan imágenes de condensación ni nódulos sospechosos. Superficies pleurales y pericardio sin alteraciones. Corazón de tamaño normal. Algunas placas calcificadas parietales en arco aórtico. Grandes vasos mediastínicos de calibre y trayecto normal. El tronco de la arteria pulmonar mide 30 mm. Catéter central con reservorio en pared torácica derecha y extremo distal en vena cava superior. No se observa linfonodos mediastínicos aumentados de tamaño, algunos de ellos se encuentran calcificados.

Impresión:
Enfermedad pulmonar difusa con algunos signos de fibrosis, sin cambios significativos. Examen sin hallazgos de diseminación intratorácica de su patología de base.